TC de tórax
Hallazgos: Árbol traqueo bronquial principal permeable. No se observan imágenes de condensación ni nódulos sospechosos. No se observa derrame pleural ni pericárdico. Corazón de tamaño normal. Grandes vasos mediastínicos de trayecto y calibre normales. Ateromatosis cálcica del arco aórtico y troncos supraaórticos. No se observa adenopatías mediastínicas. Pequeña área de exostosis, con componente de partes blandas de 9 mm, en el arco posterior de la séptima costilla derecha. Fracturas costales en arcos anteriores en la 7°, 8° y 9° costilla izquierdas, con signos de consolidación parcial, bien alineadas.
Impresión diagnóstica: Pequeña exostosis de la 7° costilla derecha, de aspecto no agresivo, posiblemente osteocondroma. Fracturas costales izquierdas. Ateromatosis aórtica y de troncos supraaórticos.